Tomografía computada de tórax

Antecedentes clínicos:
Enfermedad pulmonar difusa.

Hallazgos:
Tráquea y bronquios permeables. Signos de enfermedad pulmonar intersticial caracterizado por opacidades lineales irregulares periféricas, leve aumento atenuación en vidrio esmerilado en estas mismas zonas y algunas bronquiectasias por tracción en las regiones posteriores, particularmente en la base derecha. El patrón es levemente heterogéneo. No se observa panalización. No se identifican focos de condensación, nódulos ni signos sugerentes de atrapamiento aéreo. Superficies pleurales normales. Corazón y grandes vasos de tamaño normal. Aterosclerosis aórtica. Linfonodos hiliares y mediastínicos normales. Estructura ósea sin lesiones. Esteatosis hepática.

Impresión:
Enfermedad pulmonar intersticial con elementos de fibrosis y patrón de posible neumonia intersticial usual.